Hallazgos: Examen limitado parcialmente por movimientos de hipoinsuflación. Árbol traqueo-bronquial principal permeable. No se observa imagen de condensación ni nódulos sospechosos. No se identifica neumotórax. Pericardio sin alteraciones. No se observa derrame pleural. Imágenes cistoídeas de distribución subpleural en ambos lóbulos inferiores y língula posiblemente enfisematosos y algunas bronquiectasias. Opacidades en vidrio esmerilado en segmentos posteriores bilaterales, que pueden ser por hipoventilación. No se identifican linfonodos mediastínicos aumentados de tamaño. Corazón de tamaño normal. Grandes vasos mediastínicos de calibre y trayecto conservados. Fracturas impactadas en relación a las uniones costo-condrales de los arcos costales anteriores izquierdos entre la 2ª y 7º costillas, sin desplazamiento significativo. Fractura del tercio proximal de la clavícula izquierda, con desplazamiento de hasta 5 mm entre sus segmentos principales, asociado a un hematoma de las partes blandas adyacentes. Fracturas lineales no desplazada de las apófisis transversas izquierdas desde T2 hasta T9. Fracturas de las cabezas costales del 2do, 4to, 5to y 6to arcos izquierdos. Fracturas de aspecto antiguo en las apófisis espinosas de D11 y D12.
Impresión: Fractura de clavícula izquierda y hematoma de las partes blandas adyacentes. Múltiples fracturas no desplazadas en apófisis transversas izquierdas entre T2 a T9 Fracturas en cabezas costales izquierdas entre el 2º al 6º arco. Fracturas impactadas entre las 2ª y 7ª uniones costo-condrales izquierdas.